INFORME DE TC DE TÓRAX
DESCRIPCIÓN DE HALLAZGOS: Árbol traqueo-bronquial principal permeable. Pulmones adecuadamente insuflados, sin imágenes de condensación ni nódulos sospechosos. Superficies pleurales y pericardio sin alteraciones. Corazón de tamaño normal. Grandes vasos mediastínicos de trayecto y calibre normales. Linfonodos paratraqueal superior izquierdo y pericárdico, descritos en estudios previos, sin cambios significativos. Esqueleto torácico sin lesiones traumáticas ni infiltrativas evidentes. Leve aumento de tamaño difuso de la glándula tiroides. Marcada disminución de volumen e infiltración grasa de los músculos de la cintura escapular izquierda, sin cambios.
IMPRESIÓN DIAGNÓSTICA: Linfonodos paratraqueal derecho y pericárdico, sin cambios.